Informe de TC de tórax

Hallazgos:
El tronco de la arteria pulmonar se observa de calibre normal, así como sus ramas. No se observa defectos de llene sugerentes de trombos. Cámaras cardíacas de tamaño normal. No se observa linfonodos mediastínicos aumentados de tamaño. Finas bandas atelectásicas o cicatriciales en el segmento lingular y el lóbulo inferior izquierdo. El árbol bronquial se observa permeable. Nódulo paravertebral superior izquierdo de 1.8 cm, sin cambios significativos con respecto a tomografía previa del 13.05.2010. Placas pleurales calcificadas en la base del hemitórax izquierdo (antecedente de pleurodesis).

Impresión:
Nódulo paravertebral izquierdo posiblemente de origen neurogénico, sin cambios significativos con respecto a TAC previo.